TC de tórax
Descripción de hallazgos: Artefacto de movimiento. Árbol tráqueo-bronquial principal permeable. Grandes vasos mediastínicos de trayecto y calibre normal. Pulmones bien insuflados, sin imágenes de condensación. Numerosos nódulos pulmonares y opacidades nodulares no calcificadas bilaterales que varían entre 1 y 3 mm que predominan en los lóbulos superiores. Nódulo de 6 mm en el lóbulo medio. No se observa linfonodos mediastínicos aumentados de tamaño. Corazón de tamaño normal.
Impresión: Numerosos nódulos y opacidades pulmonares bilaterales pequeñas que pueden estar en contexto de un compromiso inflamatorio-infeccioso o enfermedad pulmonar asociada al tabaco (bronquiolitis respiratoria). Nódulo pulmonar derecho de naturaleza indeterminada.